Informe de TC de tórax
Hallazgos: Tráquea y bronquios principales permeables. Disminución relativa de diámetro coronal de la tráquea Pulmones adecuadamente insuflados, con moderado enfisema. Tenues opacidades reticulares en las bases pulmonares, sin cambios. No observo nódulos pulmonares sospechosos. Escasas imágenes de impactación mucosa bronquial. Ateromatosis cálcica aórtica y coronaria. No observo adenopatías mediastínicas.
Impresión: No se demostró evidencia de diseminación torácica. Resto sin cambios.